Informe de TC de tórax

Hallazgos:
Árbol tráqueo-bronquial principal permeable. No se observa focos de condensación ni nódulos sospechosos. Bandas atelectásicas bibasales mayores a izquierda y en el segmento medial del LM. Pequeño derrame pleural izquierdo. Grandes vasos mediastínicos de trayecto y calibre normal. Corazón de tamaño normal. Placas calcificadas en arterias coronarias. No se observan linfonodos mediastínicos mayores de 10 mm. Esqueleto torácico sin lesiones destructivas.

Impresión:
Atelectasias bibasales y en lóbulo medio. Ateromatosis cálcica coronaria.